TC de tórax

Hallazgos:
Árbol traqueo-bronquial principal permeable. Grandes vasos mediastínicos de calibre y trayecto normal. No se observa focos de condensación. Pequeño nódulo calcificado de 3 mm en el segmento basal anterior del lóbulo inferior derecho (imagen 215). No se identifica derrame pleural ni pericárdico. Linfonodos mediastínicos de tamaño normal. Remanente tímico en el mediastino anterior. Corazón de tamaño normal No se observa lesiones óseas torácicas traumáticas ni destructivas. Nódulo sólido de 12mm en la glándula suprarrenal izquierda. Imágenes osteolíticas en el cuerpo vertebral y en el pedículo derecho de L1, donde además se observa una área esclerótica parcialmente delimitada. Otra lesión de similares características, pero más pequeña, compromete el pedículo izquierdo de T9. También hay algunas pequeñas imágenes hipodensas en cuerpos vertebrales dorsales y en el cuerpo del esternón.

Impresión:
Pequeño nódulo pulmonar derecho de naturaleza indeterminada. Nódulo suprarrenal izquierdo. Compromiso óseo mixto vertebral de L1 y T9 y pequeñas lesiones osteolíticas del esqueleto axial, según lo descrito, que pueden ser de origen secundario. Se sugiere complementar estudio con RM de columna.